Tomografía computada de tórax
Hallazgos: Árbol traqueo-bronquial principal permeable, con algunas secreciones traqueales. Atelectasia parcial del lóbulo medio asociado bandas parenquimatosa aspecto residual. Bandas atelectásicas subsegmentarias basales. Engrosamiento septal en los lóbulos superiores Foco de condensación en segmento apicoposterior de lóbulo superior izquierdo, periférico, con broncograma aéreo. Atelectasia y condensación basal posterior derecha. Se observan al menos cinco nódulos en el lóbulo superior derecho, el mayor de ellos de 7 mm (imagen 131). Presenta tenue vidrio esmerilado adyacente. También se observa un nódulo de 5 mm en el lóbulo superior izquierdo. Leve derrame pleural bilateral. Leve derrame pericárdico. Corazón de tamaño normal. Grandes vasos mediastínicos de trayecto y calibre normales, con algunas placas ateromatosas calcificadas aórticas y de troncos supraaórticos. Calcificaciones en arterias coronarias. No se observan linfonodos mediastínicos aumentados de tamaño. Esqueleto torácico sin lesiones traumáticas ni infiltrativas evidentes. Catéter venoso central con su extremo distal en vena cava superior.
Impresión diagnóstica: Focos de condensación en el lóbulo superior izquierdo y lóbulo inferior derecho, asociado a algún nódulos pulmonares, que pueden estar en contexto de una aspergilosis. Leve derrame pleural bilateral, mayor a derecha. Leve derrame pericárdico. Atelectasia parcial cicatricial del lóbulo medio. Ateromatosis aórtica y coronaria.